ANTECEDENTES CLÍNICOS: Obstrucción de la respiración. No se cuenta con exámenes previos.
DESCRIPCIÓN DE HALLAZGOS: Vía aérea principal permeable. Discreta dilatación bronquial cilíndrica en lóbulo medio, língula y lóbulos inferiores. No se observa focos de condensación ni nódulos pulmonares sospechosos. Tenue atenuación en mosaico pulmonar bilateral, más acentuada a izquierda, con algunos lobulillos de atrapamiento aéreo en espiración. Grandes vasos mediastínicos de calibre normal. Calcificaciones parietales en el arco aórtico y troncos supraaórticos. No se observaron adenopatías. Corazón de tamaño normal, no se observa derrame pericárdico. Tampoco derrame pleural. Sin lesiones óseas de carácter agresivo.
IMPRESIÓN DIAGNÓSTICA: Algunas bronquiectasias bilaterales y posible enfermedad de la vía aérea pequeña. Ateromatosis aórtica.